DESCRIPCIÓN DE HALLAZGOS:
Árbol traqueo-bronquial principal permeable. No se observa focos de condensación ni nódulos pulmonares de morfología sospechosa. Banda atelectásica en el lóbulo medio. No se observa derrame pleural ni pericárdico. Corazón de tamaño normal. Grandes vasos mediastínicos de trayecto calibre normal. Pequeña placa de ateroma calcificada en tronco arterial braquiocefálico derecho. Como variante anatómica, la arteria vertebral izquierda nace del arco aórtico. Esqueleto torácico sin lesiones traumáticas ni destructivas evidentes. Ascenso del fondo gástrico al tórax, compatible con hernia hiatal.

IMPRESIÓN DIAGNÓSTICA:
Hernia hiatal.